HALLAZGOS:
Árbol tráqueo bronquial principal permeable. No se observa focos de condensación. Nódulos menores de 3 mm en el lóbulo medio (imagen 188 y 199). No se identifican nódulos sospechosos. Superficies pleurales y pericardio sin alteraciones. Corazón de tamaño normal. Grandes vasos mediastínicos de calibre y trayecto habituales. No se observa linfonodos mediastínicos mayores de 10 mm. Esqueleto torácico sin lesiones infiltrativas.

IMPRESIÓN:
Pequeños nódulos pulmonares de naturaleza indeterminada.